Tomografía computada de tórax

Descripción de hallazgos:
Tráquea y bronquios principales permeables, de calibre normal. Múltiples focos en vidrio esmerilado panlobares de distribución periférica. Focos de condensación subpleurales y peribronquiales en segmento lateral del lóbulo medio, lingula y en segmentos basales bilaterales asociado a bronquiectasias. No se observa derrame pleural ni neumotórax. No se observa linfonodos mediastínicos mayores de 10 mm. Corazón de tamaño normal. Sin derrame pericárdico. Grandes vasos mediastínicos de trayecto y calibre normal. Placa parietales calcificadas en arco aórtico. Esqueleto torácico sin lesiones infiltrativas ni traumáticas evidentes. Incidentalmente se identifica colelitiasis

Impresión:
Focos de condensación con distribución similar a una neumonía organizada, hallazgo que se encuentra dentro de los condiderados típicos para neumopatia Covid19. Colelitiasis.